Hallazgos: Examen limitado en visualización por artefacto de movimiento. Árbol traqueo-bronquial principal permeable. Se observa opacidades en vidrio esmerilado, con condensaciones perihiliares que comprometen casi la totalidad de ambos campos pulmonares de predominio en lóbulos superiores, con discreto respeto a subpleural. Asociado a estos cambios se observa engrosamiento peribroncovascular . Superficies pleurales y pericardio sin alteraciones. Corazón de tamaño normal. Tronco de la arteria pulmonar dilatado, mide 32 mm de diámetro. Placas de ateroma calcificado en aorta ascendente, arco aórtico, aorta descendente y arterias coronarias. Adenopatías pretraqueales, subcarinales y cervicales inferiores de hasta 12 mm. Extenso compromiso óseo difuso que compromete el esqueleto axial y ambos húmeros de aspecto infiltrativo.
Impresión: Extensas opacidades en vidrio esmerilado con condensaciones perihiliares que impresionan estar en el contexto de Sindrime distress respiratorio. Adenopatías mediastínicas y cervicales inferiores. Signos de hipertensión pulmonar. Ateromatosis aórtica y de arterias coronarias. Extenso compromiso óseo difuso de aspecto infiltrativo.